Descripción de hallazgos:
Opacidades pleuropulmonares periféricas en ambos lóbulos superiores, asociadas a distorsión de la arquitectura pulmonar y signos de fibrosis, con desplazamiento de estructuras broncovasculares, cisuras y bronquiolectasias por tracción respectivamente. Discreta dilatación de estructuras bronquiales centrales, sin fibrosis en el parénquima pulmonar que las rodea. No se observa patrón micronodular ni evidencias de panal. Los lóbulos inferiores están respetados. Linfonodos mediastinicos menores de 10 mm en el eje menor. No se observa adenopatías hiliares. Traquea y bronquios principales permeables. Corazon de tamaño normal.

Impresión diagnóstica:
Enfermedad pulmonar fibrosante con características sugerentes de fibroelastosis pleuropulmonar.